TC de tórax

Descripción de hallazgos:
Árbol tráqueo bronquial principal permeable. Se ha retirado tubo traqueal. Pequeño traqueocele en región posterolateral izquierda. Se ha resuelto neumotórax bilateral descrito en el examen anterior, y significativa disminución del enfisema de las partes blandas de la pared torácica y del neumomediastino. Persisten algunos signos de enfisema intersticial principalmente en pulmón derecho. Tenue patrón en vidrio esmerilado basal bilateral mayor a derecha. Derrame pleural bilateral mayor a derecha asociado atelectasias pasivas, Corazón de tamaño normal, con relación VD / VI menor a 1. Grandes vasos mediastínicos de calibre y trayecto conservados. Tronco de la arteria pulmonar mide 26 mm. No se observa linfonodos mediastínicos aumentados de tamaño. Línea venosa yugular derecha con extremo distal en vena cava superior. Tubo enteral avanzado a estómago. Hígado de tamaño aumentado y bordes irregulares, nodulares, asociado a cortocircuitos portosistémicos y ascitis sugerentes de daño hepático crónico con hipertensión portal.

Impresión:
No se observa imagenes sugerentes de aspergillosis invasiva. Derrame pleural bilateral asociado a atelectasias pasivas de mayor cuantía que en examen anterior. Resolución del neumotórax y significativa disminución del neumomediastino, enfisema intersticial y enfisema de la pared torácica. Daño hepático crónico con hipertensión portal caracterizado por ascitis y cortocircuito portosistémico.